HALLAZGOS: Tráquea y bronquios principales de calibre y trayecto conservado. Grandes vasos de calibre normal. Placas ateromatosas calcificadas en aorta y arterias coronarias. Pulmones adecuadamente insuflados. Bandas atelectásicas subsegmentarias en segmentos basales posteriores y segmento medial del lóbulo medio. Pequeña área de vidrio esmerilado y opacidades centro-lobulillares en segmento lateral del lóbulo medio. No se observa derrame pleural ni neumotórax. Nódulo de 2 mm en segmento anterior del lóbulo superior derecho. Nódulos de 2 y 3 mm en língula y lóbulo inferior izquierdo Corazón de tamaño normal. Impresiona de pared engrosada en el VI. No se observa adenopatías mediastínicas, hiliares o parietales.
IMPRESIÓN: Bandas atelectásicas subsegmentarias bibasales y en segmento medial del lóbulo medio. Pequeño foco de bronquiolitis inflamatoria en segmento lateral del lóbulo medio. Pequeños nódulos pulmonares de naturaleza indeterminada. Ateromatosis cálcica aórtica y coronaria.